Informe de TC de tórax

Hallazgos:
Examen técnicamente adecuado, con buena opacificación del tronco arterial pulmonar y sus ramas. No se observan defectos de llene intraluminales en el árbol arterial pulmonar. La del tronco de la arteria pulmonar mide 27 mm. Cavidades cardiacas con relación VD/VI menor a 1. Calcificaciones en arterias coronarias. Grandes vasos mediastínicos de calibre y trayecto normales. Ateromatosis aórtica y de vasos supraaórticos. Pleura y pericardio sin alteraciones. No se identifican linfonodos mediastínicos ni hiliares mayores de 10 mm. Tráquea y bronquios principales permeables. Nódulo sólido de 14 mm en el segmento superior del lóbulo inferior izquierdo (imagen 125). Finas bandas atelectásicas en el lóbulo inferior izquierdo.

Impresión:
Sin evidencia de tromboembolía pulmonar. Nódulo sólido del LII de naturaleza indeterminada. Ateromatosis aortica y coronaria